TOMOGRAFÍA COMPUTADA DE TÓRAX

HALLAZGOS:
Árbol tráqueo-bronquial principal permeable. Grandes vasos mediastínicos de trayecto y calibre normal. Pulmones bien insuflados, sin sombras de condensación ni nódulos. Focos de fibrosis apicales bilaterales con pequeñas calcificaciones. No se observa derrame pleural. No se observa linfonodos mediastínicos aumentados de tamaño. Corazón de tamaño normal. Linfonodos aumentados de tamaño en la porción superior de la pared torácica, axilares, sub y supraclaviculares derechos, el mayor de ellos de 22 mm en localización axilar, con centro hipodenso.

IMPRESIÓN DIAGNÓSTICA:
Adenopatías cervicales, axilares y torácicas superiores derechas de naturaleza indeterminada.